TC de tórax
Hallazgos: Árbol traqueo bronquial principal permeable. Pulmones con moderado enfisema paraseptal y centrolobulillar, de predominio en lóbulos superiores. Patrón en mosaico pulmonar bilateral, de predominio en lóbulos inferiores, que ante maniobras de espiración se acentúa, hallazgo sugerente de atrapamiento aéreo. No se identifican imágenes de condensación ni nódulos mayores de 4 mm. Pleura y pericardio sin alteraciones. Corazón de tamaño conservado. Calcificaciones en el plano valvular aórtico. Grandes vasos mediastínicos y supraaórticos de trayecto y calibre normal. Calcificaciones parietales aórticas. No se observa derrame pleural. Linfonodos retrocrurales derechos de hasta 14 mm. Hernia hiatal por deslizamiento. Esqueleto torácico sin lesiones destructivas.
Impresión: Adenopatías retrocrurales derechas. Enfisema pulmonar y signos de bronquiolitis constrictiva. Hernia hiatal. Ateromatosis cálcica de la aorta.